Tomografía computada de tórax
Hallazgos: Examen hipoinsuflado y con artefacto de movimiento. Árbol tráqueo-bronquial principal permeable. Grandes vasos mediastínicos de trayecto y calibre normal. Pulmones sin sombras de condensación ni nódulos. No se observa derrame pleural. No se observa linfonodos mediastínicos mayor de 10 mm. Corazón de tamaño normal. Pequeña lesión focal en segmento VII hepático que mide 5 mm, posiblemente un quiste.
Impresión: Pequeña imagen hipovascular hepática. Resto del examen sin hallazgos de significado patológico